TC de tórax

Descripción de hallazgos:
Arbol tráqueo bronquial principal permeable. Engrosamiento bronquial bilateral de contorno liso. No se observan focos de condensación. No se observan nódulos pulmonares mayores a 3 mm. Banda atelectásica en el lóbulo medio. Superficies pleurales y pericardio sin alteraciones. Corazón de tamaño normal. Grandes vasos mediastínicos de trayecto y calibre normales. Placas calcificadas de ateromatosis en el cayado aórtico. No se observa linfonodos mediastínicos aumentados de tamaño. Esqueleto torácico sin lesiones.

Impresión:
Engrosamiento bronquial bilateral que sugiere cambios inflamatorios. Aterosclerosis aórtica.